Hallazgos:
Árbol traqueo-bronquial principal permeable. No se observa imágenes de condensación ni nódulos mayores de 4 mm. Atelectasias subsegmentarias basales posteriores izquierdas. No se observa derrame pleural ni pericárdico. Corazón de tamaño normal. Extensa ateromatosis calcificada de arterias coronarias y sus ramas. Calcificación valvular aórtica. Tronco de la arteria pulmonar aumentado de calibre, mide 33 mm. Resto de grandes vasos mediastínicos de calibre y trayecto conservado. Placas calcificadas parietales aórticas que se distribuyen en el cayado y aorta descendente. En la aorta ascendente no se observan placas de calcio. Placas de calcio en vasos supraaórticos. No se observa linfonodos mediastínicos aumentados de tamaño. Esqueleto torácico sin lesiones traumáticas sin infiltrativas evidentes. En los segmentos visibles del abdomen se identifica leve disminución de la densidad hepática.

Impresión:
Extensa ateromatosis de vasos coronarios. Ateromatosis aórtica y de vasos supraórticos. Aumento de calibre del tronco de la arteria pulmonar. Esteatosis hepática.